INFORME DE TC DE TÓRAX
DESCRIPCIÓN DE HALLAZGOS: Vía aérea central permeable. Opacidades parcheadas en vidrio esmerilado predominantemente periféricas que comprometen todos los lóbulos pulmonares, con focos condensantes en lóbulos inferiores, y en menor medada LM, língula y segmento apical del LSD. Leve enfisema paraseptal. Superficies pleurales y pericardio sin alteraciones. Corazón de tamaño normal. Grandes vasos mediastínicos de trayecto y calibre conservados. Lipoma paracavo sin significado patológico. No se observa adenopatías mediastínicas mayores de 10 mm. Pequeñas adenopatías calcificadas sin significado patológico actual. Disminución difusa de la densidad hepática. No se identifica lesiones óseas destructivas. Caja intersomática en columna cervical (C4-C5).
IMPRESIÓN: Hallazgos pulmonares altamente sugerentes de Neumonía por COVID 19. Leve enfisema pulmonar. Esteatosis hepática difusa.